TC de tórax
Descripción de hallazgos: Engrosamiento bronquial difuso bilateral. Pulmones sin imágenes de condensación ni nódulos. Bandas atelectasicas basales en el lóbulo medio y lingula. Enfisema centrolobulillar y paraseptal en los lóbulos superiores. Grandes vasos mediastínicos de trayecto y calibre normal. No se observa derrame pleural. No se observa linfonodos mediastínicos aumentados de tamaño. Corazón de tamaño normal.
Impresión: Signos inflamatorios bronquiales. Enfisema pulmonar.